Informe de TC de tórax
Hallazgos: Árbol traqueo bronquial principal permeable. Los nódulos visibles en estudio previo han aumentado de tamaño, a modo de ejemplo un nódulo ubicado en el plano cisural izquierdo, en el estudio previo media 8 mm y en el actual 11 mm. Un nódulo ubicado en el plano cisural derecho en el estudio anterior media 1.6 y en el actual 1.9 cm, un nódulo ubicado en el segmento lateral del lóbulo medio media 3 mm y actualmente mide 5 mm. Así mismo se han hecho evidentes nuevos nódulos a modo de ejemplo dos nódulos de 3 mm cada uno ubicado en el segmento anterior del lóbulo superior izquierdo no eran visibles en el estudio previo. No se observa derrame pleural. No se observa neumotórax. Las adenopatías mediastínicas y de ambos hilios pulmonares han aumentado de tamaño, las de región subcarinal en el estudio previo median 2.9 y en el estudio actual miden 3.9 cm, , las adenopatías predominan en hilio pulmonar derecho, región paratraqueal inferior y subcarinal. Aorta y arteria pulmonar mantienen calibre normal. Corazón de tamaño normal. Derrame pericárdico laminar en la región anterior al ventrículo derecho. En forma incidental los cortes que incluyen abdomen muestran disminución de la densidad tomográfica del hígado, difusa.
Impresión diagnóstica: Control de adenopatías hiliares, mediastínicas y nódulos pulmonares, han aumentado de tamaño y número respecto al control previo. Esteatosis hepática difusa.